Informe de TC de tórax
Hallazgos: Examen técnicamente adecuado, con buena opacificación de la arteria pulmonar y sus ramas. Defectos de llene arterial y dilatación desde el origen de la rama de la arteria pulmonar para lóbulo inferior derecho y el lóbulo medio, compatibles con trombos de aspecto agudo, que se extienden a ramas segmentarias y subsegmentarias. También hay dilatación y defecto de llenado de ramas de la arteria pulmonar para los segmentos basales del LII y el segmento anterior y língula del LSI. Tronco de la arteria pulmonar de 23 mm de diámetro. Cámaras cardiacas de tamaño conservado, con relación VD/VI < 1. Grandes vasos mediastínicos sin alteraciones. No se observan linfonodos mediastínicos aumentados de tamaño. Superficies pleurales y pericardio sin alteraciones. Árbol traqueo-bronquial principal permeable. Pulmones adecuadamente insuflados. Foco de condensación en el segmento basal anterior del lóbulo inferior derecho. Áreas focales de opacidad en vidrio esmerilado, de base pleural en el segmento basal lateral y basal posterior del lóbulo inferior derecho. Atelectasias subsegmentarias bibasales con algunas áreas de vidrio esmerilado periféricas, más acentuado derecha. Esqueleto torácico sin lesiones.
Impresión: Tromboembolismo pulmonar agudo bilateral, multisegmentario, sin signos de sobrecarga ventricular derecha. Focos de condensación y vidrio esmerilado basal derecho, probablemente en contexto de infartos.